TC de tórax

Descripción de hallazgos:
Árbol traqueo - bronquial principal permeable. Engrosamiento difuso de las paredes bronquiales. Gran foco de condensación en lóbulo inferior derecho y LM. Pequeño foco de relleno alveolar en el segmento posterior de lóbulo superior derecho, Atelectasia de segmento basal posterior izquierdo. Algunas zonas de enfisema de predominio centroacinar en ambos campos pulmonares. Tenue vidrio esmerilado perihiliar en lóbulos superiores. Extensa colección hipodensa ovalada en la periferia del lóbulo inferior derecho, con densidad heterogénea, mayor que el agua, que ejerce efecto de masa sobre el parénquima adyacente que impresiona marginada por parénquima pulmonar, mide aproximadamente 14 cm en su eje mayor. Derrame pleural leve a izquierda y moderado a derecha. No se observa derrame pericárdico. Pequeñas calcificaciones pleurales bilaterales, inespecíficas. Corazón aumentado de tamaño, con aumento de tamaño de las aurículas. Prótesis en válvula aórtica. Venas yugular interna izquierda e innominada pequeñas, con desarrollo de colaterales mediastínicas y en pared torácica a izquierda. Arteria pulmonar de 30 mm de diámetro. Placas parietales calcificadas en aorta, coronarias y en troncos principales. Aumento de calibre de la aorta ascendente distal y del arco aórtico hasta 41 mm. Linfonodos mediastínicos de hasta 10 mm. Espondilosis dorsal multisegmentaria. No se observan lesiones óseas traumáticas ni infiltrativas. Sonda enteral avanzada hasta estómago. Marcapasos en pared torácica izquierda con electrodos con extremos en aurícula y ventrículo derechos. Electrodos epicárdicos. Alambres de esternotomía continuos. Glándula tiroides heterogénea con pequeños nódulos hipodensos. Líquido libre peritoneal perihepático.

Impresión:
Condensaciones del LID, LSD y LM, compatibles con neumonía. La colección periférica del lóbulo inferior derecho sugiere neumonía necrotizante. Atelectasia basal izquierda. Derrame pleural bilateral. Enfisema pulmonar. Cardiomegalia. Trombosis crónica de vena yugular interna izquierda y vena innominda. Ateromatosis aórtica, supraaórtica y de arterias viscerales. Dilatación aórtica. Ascitis leve.